Informe de TC de tórax

Descripción de hallazgos:
Árbol tráqueo-bronquial principal permeable. Pulmones adecuadamente insuflados, sin imágenes de condensación. Numerosos pequeños nódulos sólidos bilaterales de entre 2 y 4 mm. A modo de ejemplo en el LSD (imágenes 71, 80, 99, 100 y 118), en lóbulo medio (imágenes 140, 135, 187, 234), en lóbulo inferior derecho (imágenes 174, 182), en lóbulo superior izquierdo (imagen 157), língula ( imagen 167) y en el lóbulo inferior izquierdo (imágenes 210 y 235). Superficies pleurales y pericardio sin alteraciones. Corazón de tamaño normal. Grandes vasos mediastínicos de trayecto y calibre normales. Tronco de la arteria pulmonar de 24 mm de diámetro. Múltiples adenopatías axilares derechas y retropectorales de hasta 24 mm, algunas con centro hipodenso, sugerente de necrosis y que tienden a agruparse. Esqueleto torácico sin lesiones de aspecto destructivo evidentes. Pequeña imagen esclerótica en la glenoides derecha con densidad de 1660 UH, posiblemente un foco de enostosis. Nódulo tiroideo derecho de 10 mm, parcialmente calcificado en su pared. Lesión masiforme en la mama derecha de hasta 32 mm de diámetro, con realce heterogéneo y de bordes multilobulados.

Impresión diagnóstica:
Múltiples nódulos pulmonares sólidos bilaterales de naturaleza indeterminada. Lesión masiforme mamaria derecha de aspecto neoplásico asociada a la presencia de adenopatías axilares y retropectorales ipsilaterales. Nódulo tiroideo derecho.